Descripción de hallazgos:
Engrosamiento mamelonado difuso del pericardio, con áreas hipodensas centrales que pueden corresponder a líquido por necrosis. Contacta a izquierda con la superficie pleural de la pared anterolateral, no pudiendo descartar invasión de ésta. Cámaras cardíacas de tamaño normal. La vena pulmonar inferior izquierda se observa comprimida por el engrosamiento pericardico, pero permeable. Reflujo de medio de contraste hacia venas suprahepáitcas, No se observa signos de edema pulmonar. La tráquea se observa permeable. Adenopatía paracardiaca izquierda de 12 mm de diámetro, El bronquio de la língula se observa comprimido por el aumento de volumen pericardico, lo que provoca atelectasia en este segmento. También se observa disminución de volumen del lóbulo inferior, con abundantes bandas atelectásicas en sus segmentos basales.